Tomografía computada de tórax

Descripción de hallazgos:
Sonda enteral con su extremo distal a nivel de la tercera porción del duodeno. Árbol traqueo-bronquial principal permeable, con tubo traqueal a 3 cm de la carina. No se observan nódulos pulmonares mayores a 4 mm. Derrame pleural derecho leve. Foco de condensación del lóbulo inferior izquierdo, con zonas de atenuación en vidrio esmerilado y septos interlobulillares engrosados. Defecto de llene en la arteria interlobar derecha, compatible con trombo. Bandas densas basales izquierda, compatibles con fenómenos atelectasicos subsegmentarios. Corazón de tamaño aumentado. Pericardio sin alteraciones. Grandes vasos mediastínicos de trayecto conservado. No se observan linfonodos mediastínicos aumentados de tamaño. Vía venosa central subclavia derecha con su extremo distal a nivel de la aurícula derecha. Trombosis parcial a nivel de la vena yugular izquierda, con extensión hacia distal a nivel de vena cava superior.

Impresión:
Imagen compatible con trombo en arteria interlobar derecha. Foco de condensación basal derecho, posiblemente infarto o foco hemorragico en relación al fenómeno embólico. Trombosis parcial a nivel de la vena yugular derecha con extensión a la VCS